TC DE TÓRAX
HALLAZGOS: Árbol traqueo-bronquial principal permeable. Bronquiectasias cilíndricas aisladas del lóbulo medio, língula y segmento posterior del LID, de paredes finas. Pulmones sin imágenes de condensación. Atelectasia parcial del segmento superior del lóbulo inferior izquierdo. Atelectasias subsegmentarias en la língula y segmentos basales posteriores de los lóbulos inferiores. Nódulo de 3 mm segmento anterior del LSD (imágenes 88). Mínimo enfisema paraseptal y en menor medida centrolobulillar. Superficies pleurales y pericardio sin alteraciones. Leve derrame pericárdico. Corazón de aumentado de tamaño a expensas principalmente del ventrículo izquierdo, con engrosamiento del septum interventricular. Aorta elongada, con placas calcificadas parietales en el arco aórtico y troncos supraaórticos. Dilatación del tronco de la arteria pulmonar con un calibre de hasta 35 mm. Resto de los grandes vasos mediastínicos de trayecto y calibre normales. Extensa ateromatosis coronaria. Adenopatía subcarinal de 12 mm, no observo otros linfonodos mediastínicos aumentado de tamaño. Esqueleto torácico sin lesiones destructivas ni infiltrativas evidentes.
IMPRESIÓN DIAGNÓSTICA: Bronquiectasias aisladas, mínimo enfisema pulmonar. Leve derrame pericárdico. Signos de hipertensión pulmonar. Ateromatosis aortocoronaria. Adenopatía mediastínica. Pequeño nódulo pulmonar indeterminado.